Descripción de hallazgos: Vía aérea principal permeable con algunas secreciones en traquea que se movilizan post tos. No se observan imágenes de condensación. Escaso enfisema centrolobulillar. Nódulo subsólido (imagen 120) de 6 mm en segmento lateral del lóbulo medio, sin cambios. No han aparecido nuevos nódulos. Superficies pleurales y pericárdicas sin alteraciones. Corazón de tamaño normal. Grandes vasos mediastínicos de calibre y trayecto normal. El tronco de la arteria pulmonar mide 22 mm y la aorta ascendente mide 29 mm. No se observan linfonodos mediastínicos de más de 10 mm de diámetro menor. Linfonodo hiliar derecho de 10 mm, sin cambios. No se observan lesiones destructivas en esqueleto torácico. Cambios degenerativos a nivel de columna torácica. Reservorio subcutáneo pectoral izquierdo con catéter con extremo distal insinuado en aurícula derecha.
Impresión: Nódulo subsólido persistente en el lóbulo medio, sin cambios respecto a examen previo. Mínimo enfisema pulmonar.